Tomografía computada de tórax

Hallazgos:
Vía aérea principal permeable. Abundante contenido endoluminal en el árbol bronquial del LII. Tubo traqueal con extremo distal en posición baja, a 16 mm de la carina. Progresión del compromiso pulmonar multifocal, con significativa mayor extensión y densidad de los focos de condensación, y desarrollo de atelectasias completas de ambos lóbulos inferiores. Se ha agregado leve derrame pleural derecho y laminar izquierdo, predominantemente cisural. Corazón de tamaño aumentado, con dilatación de ambos ventrículos, no se observa derrame pericárdico. Defecto de llene parcial en la vena cava inferior, en el segmento entre la aurícula derecha y la emergencia de las venas suprahepáticas, compatible con trombo de aspecto agudo. Cánulas de ECMO veno - venoso yugular izquierda con extremo distal en vena cava superior y femoral derecha con extremo distal en vena cava inferior retrohepática, caudal al trombo descrito. Catéter venoso de inserción periférica derecho con extremo distal en vena cava superior y otro izquierdo con extremo distal en vena braquiocefálica. El resto de los grandes vasos mediastínicos se observan permeables y de calibre normal. Adenopatía paratraqueal superior derecha y subcarinales de hasta 18 mm. Sonda enteral con extremo distal en el cuerpo gástrico. No se observa lesiones óseas de aspecto agresivo.

Impresión:
Trombo agudo parcialmente oclusivo en la vena cava retrohepática. Signos de sobrecarga cardíaca con dilatación biventricular. Significativa progresión del compromiso pulmonar multifocal condensante, con desarrollo de atelectasias completas de ambos lóbulos inferiores y abundante contenido endobronquial en el LII. Ha aparecido leve derrame pleural derecho y laminar izquierdo. Adenopatías mediastínicas, de aspecto reactivo. Resto sin nuevos hallazgos significativos.